Tomografía computada de tórax

Hallazgos:
Árbol traqueo-bronquial principal permeable. No se observa focos de condensación. Nódulo solido de 7 mm en segmento antero basal del lóbulo inferior izquierdo (imagen 280), no visualizado en estudio previo. Nódulo sólido del segmento basal posterior del lóbulo inferior derecho ha aumentado de tamaño a 8 mm (imagen 292). Enfisema paraseptal leve en lóbulo superior derecho. Superficies pleurales y pericardio sin alteraciones. Corazón de tamaño normal. Grandes vasos mediastínicos de trayecto y calibre conservados. Placas de ateroma aórticas y en arterias coronarias. No se observan adenopatías mediastínicas. No se observan lesiones óseas destructivas. Espondilosis dorsal y cervical. Alambres de esternotomía continuos. Reservorio de quimioterapia derecho con extremo distal del catéter en vena cava superior. Hernia hiatal. Nódulos tiroideos bilaterales sin cambios significativos.

Impresión:
Nódulos pulmonares en lóbulos inferiores, sugerente de implantes secundarios.